TOMOGRAFÍA COMPUTADA DE TÓRAX

HALLAZGOS:
La arteria pulmonar y sus ramas presentan adecuada opacificación tras la administración de medio de contraste. No se identifica defectos de llenado endoluminales sugerentes de trombo. La relación ventrículo derecho - izquierdo es mayor a 1. El tronco de la arteria pulmonar se observa dilatado, midiendo 34 mm de diámetro. Aorta y ramas principales permeables, con algunas placas de ateroma calcificadas en su pared. No se identifica linfonodos mediastínicos mayores de 10 mm de diámetro. Corazón aumentado de tamaño a expensas de ambas cavidades, destacando engrosamiento de la pared del ventrículo izquierdo. No se observa derrame pericárdico. Prótesis valvular aórtica. Ambos campos pulmonares se observan disminuidos de volumen, con múltiples imágenes de retículo intralobulillar predominantemente hacia las bases asociadas a bronquiectasias por tracción, sin evidenciarse imágenes categóricas de engrosamiento septal, hallazgos que se refieren en forma incipiente en examen previo. Foco de condensación en segmento basal lateral del lóbulo inferior derecho de forma redondeada. Pequeñas áreas de enfisema paraseptal y centrolobulillar en ápices pulmonares, especialmente izquierdo. Marcapasos bicameral con extremo distal de sus electrodos en aurícula y ventrículo derechos. Leve derrame pleural bilateral, mayor a derecha.

IMPRESIÓN DIAGNÓSTICA:
Examen negativo para TEP. Enfermedad pulmonar difusa con los caracteres de fibrosis pulmonar, ya caracterizada en forma incipiente en examen del 2004. La asociación con extensas áreas en vidrio esmerilado hace plantear los diagnósticos diferenciales de infección sobreagredada por germen oportunista, fase acelerada de la enfermedad pulmonar subyacente y menos probablemente a edema cardiogénico. El foco de condensación nodular del lobulo inferior derecho puede corresponder a un foco infeccioso, sin embargo no es posible descartar lesión neoplásica por lo que se sugiere controlar. Signos de hipertensión pulmonar. Enfisema paraseptal y centrolobulillar hacia ápices pulmonares, especialmente a izquierda. Leve derrame pleural bilateral algo mayor a derecha.